TOMOGRAFÍA COMPUTADA DE TÓRAX
HALLAZGOS: Se logra adecuado contraste a nivel de arteria pulmonar y ramas segmentarias. Se observan defectos de llene compatibles con trombos en ramas lobar del LSD con extensión al segmento superior, lóbulo medio y ramas segmentaras basales anterior, posterior y medial del LID. A izquierda se observan trombos en ramas segmentaria anterior del LSI y subsegmentarias lingular y basal posterior del LID. Arteria pulmonar a nivel de la bifurcación de calibre normal. Cámaras cardiacas de tamaño normal, sin desviación de septo y con relación VD/VI menor a 1. Grandes vasos mediastínicos de trayecto y calibre normal. Placas ateromatosas calcificadas aorto coronarias. Árbol tráqueo-bronquial principal permeable, con algunas secreciones traqueales. Mínimo derrame pleural izquierdo asociado a atelectasia subsegmentaria basal ipsilateral. Leve enfisema centrolobulillar y paraseptal de predominio en lóbulos superiores. No se observa linfonodos mediastínicos aumentados de tamaño. Imágenes de aspecto quístico renales bilaterales y en segmento VI hepático. No s observan lesiones óseas destructivas.
IMPRESIÓN DIAGNÓSTICA: Tromboembolismo pulmonar segmentario bilateral sin signos de sobrecarga del ventrículo derecho. Mínimo derrame pleural izquierdo asociado a atelectasia subsegmentaria basal ipsilateral. Enfisema pulmonar. Ateromatosis aortocoronaria.